Informe de TC de tórax
Hallazgos: Árbol tráqueo-bronquial principal permeable. No se observan imágenes de condensación nódulos sospechosos. Granulomas calcificado en los segmentos lateral del lóbulo medio y en el superior del lóbulo inferior derecho, de 5 y 4 mm respectivamente. Superficies pleurales y pericardio sin alteraciones. No se observa derrame pleural. Corazón de tamaño normal. No se observa derrame pericárdico. Grandes vasos mediastínicos de calibre normal. Como variante anatómica se identifica un origen común de las arterias innominada y carótida izquierda. No se observa linfonodos mediastínicos aumentados de tamaño.
Impresión diagnóstica: Examen sin evidencia de neumonía.